Informe de TC de tórax
Hallazgos: Árbol traqueo bronquial principal permeable. No se observan imágenes de condensación ni nódulos mayores de 4 mm. Derrame pleural laminar derecho. No se observa neumotórax. Grandes vasos mediastínicos de calibre y trayecto normales. Placas de ateroma calcificadas en arco aórtico y origen de arteria subclavia izquierda. Corazón de tamaño normal. Moderado derrame pericárdico. Disminución de grosor e imagen lineal hipodensa subendocárdica en el ápex del ventrículo izquierdo compatibles con infarto antiguo. Extensas calcificaciones en arterias coronarias. Imagen nodular sólida de límites mal definidos en la región supraclavicular izquierda, que envuelve las estructuras vasculares adyacentes. No hay representación de la vena yugular interna izquierda. Linfonodos axilares y supraclaviculares izquierdos de hasta 15 mm. Linfonodos mediastínicos de tamaño normal. Imágenes líticas en el aspecto lateral izquierdo del cuerpo vertebral T2 y del 6to arco costal derecho.
Impresión: Adenopatías supraclaviculares y axilares izquierdas. Masa sólida supraclavicular izquierda, posiblemente conglomerado de adenopatías, con aparente compromiso de vena yugular interna. Lesiones líticas de cuerpo vertebral T2 y 6to arco costal derecho compatibles con implantes secundarios. Moderado derrame pericárdico y derrame pleural laminar derecho. Signos de infarto apical antiguo del ventrículo izquierdo. Ateromatosis cálcica aórtica, de troncos supraaórticos y de arterias coronarias.